INFORME DE TC DE TÓRAX

HALLAZGOS:
Tráquea y bronquios permeables, de calibre conservado. Moderado derrame pleural bilateral, simétrico, asociado a condensación atelectásica en los lóbulos inferiores. Al comparar con estudios anteriores ha disminuido significativamente la imagen de edema pulmonar. Grandes vasos de trayecto normal. El tronco de la arteria pulmonar mide 32 mm. Cambios postcirugía revascularización miocárdica. Anuloplastía mitral. Pequeñas colecciones retroesternales aplanadas, una de ellas en la región superior de aspecto hemático, sin gas en su interior. En la región pleural anterior izquierda se observa una colección aplanada de 30 UH de aspecto hemático. Leve cantidad de líquido pericárdico. Suturas metálicas esternales continuas. Leve cantidad de líquido libre perihepático.

IMPRESIÓN:
Moderado derrame pleural bilateral. Condensación atelectásica en los lóbulos inferiores, asociado al derrame. Pequeñas colecciones mediastínicas postoperatorias y en la superficie pleural anterior izquierda. Leve derrame pericárdico. Líquido libre perihepático.